Informe de TC de tórax

Hallazgos:
Árbol traqueo-bronquial principal permeable. Nódulo adosado a vaso de 4 mm en el segmento anterior del lóbulo superior derecho (imagen 66) y nódulo de 4 mm adosado a vaso en el segmento ápico-posterior del lóbulo superior izquierdo (imagen 60), todos sin cambios. No han aparecido nuevos nódulos. Superficies pleurales y pericardio sin alteraciones. Corazón de tamaño normal. Grandes vasos mediastínicos de trayecto y calibre normales. Reservorio con catéter venoso central yugular derecho con extremo distal en aurícula derecha. No se observa linfonodos mediastínicos aumentados de tamaño. Esqueleto torácico sin lesiones traumáticas ni infiltrativas evidentes.

Impresión:
Pequeños nódulos pulmonares bilaterales sin cambios respecto a examen previo.